Tomografía computada de tórax

Hallazgos:
Prótesis en posición aórtica, bien expandido y bien posicionada. Presentas un diámetro de 31 x 34 mm. Velos protésicos finos, impresionan con adecuada apertura, sin evidencia de trombos. Resto valvulares calcificados externos a la protésis en la región sinusal. Origen de las aterías coronarias sin alteraciones significativas ni áreas de estenosis. Aorta ascendente y raíz de la aorta de diámetro normal. Disminución de calibre focal y acodamiento del aspecto posterior de la aorta torácica a nivel del istmo. Mide 16 mm, e inmediatamente distal mide 28 mm. , sin presencia de colaterales. Tronco de la arteria pulmonar mide 25 mm de diámetro. El resto de los grandes vasos mediastínicos de calibre conservado. Vía aérea central permeable. Estabilidad de las opacidades reticulares y con atenuación en vidrio esmerilado basales, de predominio periférico, con respeto subpleural. Se asocia a bronquiectasias y bronquiolectasias por tracción. No se identifica panalización. No se observan nódulos imágenes de condensación ni sospechosos. No se reconoce derrame pleural. Esófago torácico moderadamente dilatado. No se identificada adenopatías mediastínicas. Esqueleto sin lesiones infiltrativas.

Impresión diagnóstica:
Prótesis aórtica sin evidencia de trombosis de los velos. Coartación de la aorta torácica sin presencia de colaterales, lo que sugiere ausencia de gradiente significativa. Enfermedad pulmonar difusa, inconsistente con UIP, con carácter de NSIP fibrosante, sin variaciones significativas.